Hallazgos: Arbol traqueobronquial principal permeable. Extenso compromiso pulmonar caracterizado por áreas de relleno alveolar y de aumento de la densidad en vidrio esmerilado con broncograma aéreo en ambos lóbulos superiores, língula y lóbulo medio. Condensación atelectásica con aspecto de atelectasia pasiva de ambos lóbulos inferiores, destacando relativa hiperdensidad del parénquima pulmonar atelectásico. Derrame pleural bilateral de moderada cuantía, mayor a derecha. Cerclajes de alambre esternal y electrodos de estimulación epicárdica. Hay una imagen retroesternal espontáneamente hiperdensa que mide aproximadamente 3,4 cm sugerente de un hematoma mediastínico en el contexto post quirúrgico. Los cortes incluyen abdomen que muestran aumento de la densidad del hígado de hasta aproximadamente 80 UH. Sonda enteral por esófago torácico con extremo distal dirigido al abdomen.
Impresión: Extensos focos de relleno alveolar bilaterales multifocal, plantea como primera posibilidad una neumonía multifocal. Derrame pleural bilateral mayor a derecha. Imagen de hematoma retroesternal. Aumento de la densidad del hígado y del tejido pulmonar atelectásico ¿uso de amiodarona?